DESCRIPCIÓN DE HALLAZGOS:
Árbol traqueo bronquial principal permeable. Nódulo de 14,5 mm en segmento apico posterior del lóbulo superior izquierdo (medía 12 mm en control previo), que presenta mayor contacto con la superficie pleural en relación a control previo. Nódulo de 5 mm en la língula subpleural , sin cambios. Nódulo de 13 mm basal en el lóbulo inferior izquierdo (medía 12 mm). Nódulo poligonal de 6 mm en el segmento lingular inferior (posiblemente linfonodo intrapulmonar), sin variaciones. No observo aparición de nuevos nódulos pulmonares. Opacidades reticulares y disminución de volumen en lóbulo superior derecho, que probablemente correspondan a secuelas de neumonitis actínica, sin variaciones. Adenopatía paraórtica de 13 mm de diámetro en el eje menor, sin variación significativa respecto a control previo disponible. Presenta un centro hipodenso, posiblemente por necrosis central. Aumento de calibre del tronco de la arteria pulmonar, que alcanza 35 mm de diámetro, con permeabilidad de sus ramas principales y segmentarias. Aorta de calibre normal. Corazón de tamaño normal. No observo derrame ni calcificaciones en el pericardio. Reservorio de quimioterapia en pared torácica superior izquierda, con extremo distal de catéter aparentemente a nivel de la vena cava superior.

IMPRESIÓN DIAGNÓSTICA:
Nódulos pulmonares con discreto aumento de sus diámetros. El del segmento apicoposterior del LSI ha aumentado en 2,5 mm su diámetro, lo que en términos de volumen representa un incremento de aproximadamente un 40% . Adenopatía mediastínica, sin variación significativa. Signos de hipertensión pulmonar. Secuelas de neumonitis actínica en lóbulo superior derecho.